Informe de TC de tórax
Hallazgos: Vía aérea principal permeable. Engrosamiento bilateral de las paredes bronquiales, inespecífico. No se observa focos de condensación ni nódulos pulmonares sospechosos. Bandas atelectásicas en el lóbulo superior derecho y lóbulos inferiores, presentes en examen previo. Algunas opacidades en vidrio esmerilado bibasales, que impresionan hipoventilatorias. No se observa derrame pleural. Superficie pleural lisa. Grandes vasos mediastínicos de calibre conservado. Escasas placas de ateroma calcificadas en aorta descendente. Corazón de tamaño normal. No se identifica adenopatías mediastínicas ni hiliares. Pequeña hernia hiatal por deslizamiento. Esqueleto torácico sin lesiones destructivas. Foco de enostosis en cuerpo vertebral dorsal medio. Imágenes hipodensas en el lóbulo hepático derecho de aspecto quístico, de hasta 14 mm.
Impresión: Sin hallazgos de significado patológico específico.